TC de tórax
Hallazgos: Examen limitado por artefacto de movimiento respiratorio y adquisición en espiración. Adecuado contraste de arteria pulmonar y ramas principales. No se observa defectos de llene sugerentes de trombos. El tronco de la arteria pulmonar mide 30 mm. Corazón globalmente aumentado de tamaño, con una relación VD-VI menor de uno. Extensas calcificaciones en arterias coronarias. Aorta torácica de calibre conservado, con placas de ateroma calcificadas parietales y en troncos supraaórticos. Linfonodos mediastínicos paratraqueales superiores derechos de hasta 10 mm. Vía aérea principal permeable. Opacidades en vidrio esmerilado pulmonares bibasales, posiblemente hipoventilatorias. Imagen nodular de 13 mm en la periferia del segmento basal anterior del lóbulo inferior derecho. Derrame pleural laminar bilateral. Esqueleto torácico sin lesiones destructivas. Alambres de cerclaje esternal continuos. Signos de cirugía de revascularización miocárdica. Leve cantidad de líquido peritoneal perihepático.
Impresión: Examen sin evidencias de tromboembolismo pulmonar. Cardiomegalia. Ateromatosis cálcica aorto-coronaria y de troncos supraaórticos. Linfonodos mediastínicos levemente aumentados de tamaño. Derrame pleural laminar bilateral. Nódulo pulmonar derecho de naturaleza indeterminada.